TC DE TÓRAX
HALLAZGOS: Árbol traqueo-bronquial principal permeable. Se observan algunas secreciones en el árbol traqueo-bronquial que se movilizan en las secuencias post tos. Se observan opacidades mal definidas en ambos ápices pulmonares asociadas a bandas fibrosas de aspecto secuelar. No se observan otros focos de condensación. Enfisema centrolobulillar moderado de predominio en ambos lóbulos superiores. Nódulo sólido de 4 mm en el segmento posterior del lóbulo superior derecho. Nódulo calcificado de 3 mm en el segmento ápico-posterior izquierdo. No se observan otros nódulos pulmonares mayores a 2 mm. Superficies pleurales y pericardio sin alteraciones. Corazón de tamaño normal. Linfonodos mediastínicos de tamaño normal. Grandes vasos mediastínicos de trayecto y calibre normal. El tronco de la arteria pulmonar mide 22 mm, la aorta ascendente 30 mm y la aorta descendente 22 mm. Calcificaciones parietales de la aorta torácica. Esqueleto torácico sin lesiones patológicas significativas.
IMPRESIÓN DIAGNÓSTICA: Enfisema centrolobulillar. Pequeño nódulo derecho de aspecto indeterminado. Secuelas parenquimatosas en ambos ápices pulmonares. Ateromatosis aórtica.